TC de tórax
Hallazgos: Examen técnicamente adecuado, con buena opacificación de la arteria pulmonar y sus ramas. No se observan defectos de llene en el árbol arterial pulmonar compatibles con trombos. Tronco de la arteria pulmonar de 24 mm de diámetro. Corazón de tamaño normal, con relación VD/VI < 1. Cambios postquirúrgicos de reemplazo valvular aórtico y de aorta ascendente, con diámetro máximo del segmento tubular de 30 mm. Prótesis tubular permeable, sin identificar colecciones periprotésicas ni en torno al anillo valvular. Moderado derrame pericárdico con un espesor de hasta 21 mm y densidad líquida. No se observa neumomediastino. Leve distracción del manubrio del esternón, con una separación de hasta 3 mm, sin colecciones adyacentes. Electrodos epicárdicos abandonados en el tórax y suturas de esternotomía continuas. Leve derrame pleural bilateral, con densidad líquida y sin signos de loculación. Se asocian atelectasias subsegmentarias en el aspecto posterior de ambos campos pulmonares, mayor en lóbulos inferiores. No se observan linfonodos mediastínicos ni axilares aumentados de tamaño. Árbol traqueo-bronquial principal permeable. Nódulo sólido de bordes lisos de 7 mm en el segmento anterior del lóbulo superior izquierdo (imagen 121), sin cambios respecto a estudio previo. Opacidades en vidrio esmerilado biapicales con tenue engrosamiento liso septal. Esqueleto torácico sin lesiones infiltrativas.
Impresión: Examen sin evidencias de tromboembolismo pulmonar. Moderado derrame pericárdico. Cambios postquirúrgicos de reemplazo valvular aórtico y de aorta ascendente. Leve derrame pleural bilateral con atelectasia parcial de lóbulos inferiores. Discretos signos de congestión pulmonar. Pequeño nódulo pulmonar izquierdo, sin cambios.